Informe de TC de tórax

Descripción de hallazgos:
Árbol traqueo-bronquial principal permeable. Pulmones adecuadamente insuflados, sin imágenes de condensación. Nódulo sólido paracisural izquierdo de 6 mm (im 79) ovalado, pudiera corresponder a linfonodo intrapulmonar; otros de 3 mm en el segmento apicoposterior del LSI (im 70) y en el segmento posterior del LSD (im 54). Leve derrame pleural izquierdo. Pequeños nódulos en la superficie pleural mediastínica del lóbulo superior izquierdo de hasta 7 mm. Corazón de tamaño normal. Calcificación del anillo mitral. Grandes vasos mediastínicos de trayecto y calibre normales. Linfonodos paratraqueales inferiores derechos de hasta 11 mm en su eje menor, hiliares bilaterales de hasta 9 mm y paracardiaca derecha de 6 mm. Algunos linfonodos prevasculares izquierdos, menores de 10 mm, con aumento de densidad del tejido adiposo adyacente. Nódulo con densidad partes blandas adyacente a los vasos mamarios internos izquierdos de 24 x 19 mm, compatible con adenopatía. Algunos linfonodos menores de 10 mm en región axilar izquierda de morfología redondeada. Compromiso infiltrativo difuso del esqueleto toracico, con lesiones de predominio lítico en vértebras y esternón. Fracturas costales anteriores izquierdas y fractura por aplastamiento de L1. Tiroides aumentada de tamaño, con nódulos bilaterales. Hernia hiatal por deslizamiento.

Impresión diagnóstica:
Adenopatías mediastínicas e hiliares bilaterales de aspecto secundario. Metástasis óseas, con fracturas costales anteriores izquierdas y acuñamiento de L1. Leve derrame pleural izquierdo y pequeños nódulos pleurales izquierdos que pudieran ser de origen secundario. Nódulos pulmonares, de origen indeterminado. Bocio multinodular. Hernia hiatal.